Tomografía computada de tórax

Descripción de hallazgos:
Vía aérea principal permeable. Pequeños traqueoceles posterolaterales derechos. No se observa focos de condensación. Los pequeños nódulos pulmonares bilaterales previamente descritos de hasta 4 mm no presentan cambios No han aparecido nuevos nódulos. Bandas atelectásicas en língula, lóbulo medio y LSD. Pequeño quiste pulmonar en el LSI, sin cambios. No se observa derrame pleural. Grandes vasos mediastínicos de calibre y trayecto normales, con placas ateromatosas de hasta 7mm en el margen inferior del arco aórtico. El tronco de la arteria pulmonar mide 27mm de diámetro. Corazón de tamaño normal. No se observan linfonodos mediastínicos mayores de 10 mm. Esqueleto torácico sin lesiones de aspecto agresivo.

Impresión:
Examen sin cambios significativos respecto a estudio anterior.